Descripción de hallazgos: Vía aérea principal permeable. Leve engrosamiento de las paredes bronquiales. No se observan focos de condensación ni nódulos mayores de 4 mm. Nódulo poligonal adyacente pericisural izquierdo de 4 mm, con características de linfonodo intrapulmonar. Pequeños nódulos centrolobulillares de predominio lóbulos superiores. Opacidades nodulares en vidrio esmerilado en la periferia del segmento apicoposterior de lóbulo superior izquierdo y en el segmento anterior de lóbulo superior derecho. Superficies pleurales sin alteraciones. Corazón de tamaño normal. Pericardio fino. Grandes vasos mediastínicos de trayecto calibre normales. No se observan adenopatías mediastínicas. Tampoco hay evidencia de lesiones óseas de aspecto agresivo. Hemangioma del cuerpo vertebral T7.
Impresión: Sin evidencia de diseminación torácica. Pequeñas opacidades nodulares en vidrio esmerilado aisladas, de aspecto inflamatorio - infeccioso. Signos de bronquiolitis respiratoria asociada al hábito tabáquico.